Informe de TC de tórax

Antecedentes:
Cáncer de recto operado. Se dispone exámenes previos para comparar.

Descripción de hallazgos:
Se observan defectos de llene centrales y dilatación en las arterias para los segmentos basales posterior y lateral del lóbulo inferior derecho y otro en arteria subsegmentaria basal lateral del lóbulo inferior izquierdo, compatibles con trombos. Árbol traqueo-bronquio principal permeable. Las impactaciones mucosas bronquiales del lóbulo medio permanecen sin cambios. Leve engrosamiento difuso de las paredes bronquiales, con algunas dilataciones bronquiales cilíndricas en lóbulo medio y, en menor medida, en lóbulos inferiores. No se observa áreas de condensación pulmonar ni nódulos pulmonares. Las áreas de vidrio esmerilado del examen previo han desaparecido. Trazas de enfisema pulmonar centrolobulillar, sin cambios. Las superficies pleurales y pericardio se encuentran sin alteraciones. Corazón de tamaño normal. Grandes vasos mediastínicos permeables, de trayecto y calibre normales. En particular, el tronco arterial pulmonar de calibre normal. Reservorio de quimioterapia en la región pectoral derecha, con extremo distal del catéter en vena cava superior, sin cambios. No se observa linfonodos mediastínicos aumentados de tamaño. Esqueleto torácico sin lesiones traumáticas ni destructivas. Pequeñas hernias diafragmáticas posteriores, con contenido adiposo, sin signos de complicación.

Impresión:
Examen sin evidencia de diseminación torácica. Tromboembolismo pulmonar agudo segmentario y subsegmentario bilateral, sin signos de sobrecarga ventricular derecha. Enfisema pulmonar.